Informe de TC de tórax
Hallazgos: Examen técnicamente adecuado, con buena opacificación de la arteria pulmonar y sus ramas. No se observan defectos de llene en el árbol arterial pulmonar compatibles con trombos. Tronco de la arteria pulmonar de 23 mm de diámetro. Cámaras cardiacas de tamaño conservado, con relación VD/VI < 1. Grandes vasos mediastínicos sin alteraciones. No se observan linfonodos mediastínicos aumentados de tamaño. Superficies pleurales y pericardio sin alteraciones. Árbol traqueo-bronquial principal permeable. Pulmones sin imágenes de condensación ni nódulos. Atelectasia de los segmentos posterior, superior y lateral del LID y bandas atelectasicas subsegmentaria basales izquierdas. Esqueleto torácico sin lesiones. Incidentalmente se aprecia pequeñas burbujas aéreas en la región cervical baja derecha, posiblemente por instalación de vía venosa central.
Impresión: Examen sin evidencias de tromboembolismo pulmonar. Atelectasia parcial del LID y bandas atelectasias subsegmentaria basales izquierdas.